Descripción de hallazgos: Examen parcialmente inspirado y con artefacto de movimiento. Árbol tráqueo-bronquial principal permeable, con algunas secreciones en tráquea y bronquio fuente izquierdo. Cambios post-quirúrgicos de lobectomía superior derecha y resección del segundo al cuarto arcos costales anteriores derechos. En el hemitórax superior derecho y en relación a las suturas se identifican progresión del tejido con densidad de partes blandas, que se extiende hacia la superficie pleural y la pared torácica, y medialmente hacia el mediastino contactando ampliamente al pericardio y al hilio pulmonar de ese lado. También hay progresión del compromiso nodular de la pleura posterior a derecha. Han aparecido masas de partes blandas de 36 mm en la pared torácica derecha adyacentes al arco anterior de la sexta y octava costillas, esta última en el trayecto transmural del tubo pleural visible en examen previo. Este compromiso de la pared se extiende al las costillas adyacentes. La lesión de partes blandas del lóbulo superior izquierdo sin cambios significativos. Se mantiene sin cambios significativos el extenso enfisema pulmonar. El derrame pleural derecho se mantiene de similar cuantía, siendo moderado. Se ha resuelto el neumotórax derecho así como el derrame pleural izquierdo. Ha aparecido leve derrame pericárdico. Corazón de tamaño normal. Ateromatosis coronaria. Grandes vasos mediastínicos de calibre y trayecto normales. Ateromatosis cálcica de aorta y vasos supraaórticos. No se observan adenopatías mediastínicas.
Impresión diagnóstica: Progresión de compromiso neoplásico del hemitórax superior derecho, con infiltración de las superficies pleural, de la pared torácica, mediastínico e hiliar pulmonar ipsilateral. Derrame pleural derecho de similar magnitud y sin signos de organización, con regresión del derrame a izquierda. Resto del examen sin cambios significativos.